Tomografía computada de tórax
Hallazgos: Vía aérea principal permeable. Traqueostomía, bien posicionada. Han aparecido pequeños focos de relleno alveolar y atelectasia bibasales. Nódulo del segmento lateral del lóbulo medio, sin cambios. Ya no se observa en vidrio esmerilado del lóbulo medio. No se observa neumotórax. Mínimo derrame pleural bilateral. Grandes vasos mediastínicos de calibre conservado. Corazón de tamaño normal, leve derrame pericárdico. Dos catéteres centrales derechos, el epicutáneo con extremo en vena cava superior y el yugular insinuado en aurícula derecha. Sonda enteral avanzada a abdomen. Aumento de volumen y densidad de partes blandas de la región cervical anterior, con leve cantidad líquido. Pequeñas adenopatías hiliares bilaterales. Adenopatías traqueales inferiores izquierdas. Ha aparecido una pequeña colección líquida de 19 x 11 mm superficial izquierda, con una burbuja de gas. Esqueleto torácico sin lesiones de carácter agresivo.